Informe de TC de tórax
Descripción de hallazgos: Aorta torácica La válvula presenta morfología tricúspide, con extensa calcificación y engrosamiento de sus velos. Calcificación severa que se extiende protruyendo hacia el tracto de salida del VI en 7 mm. Medidas (mm): Anillo -diámetros: 26,2 x 20,2 - Área: 423 mm². - Perímetro: 76,3 Senos de Valsalva 26 mm de ancho por 12 mm altura. Unión sino-tubular 20 Aorta ascendente 30 Aorta descendente 21 Distancia tronco izquierdo -anillo : 15 Distancia c. derecha - anillo : 14 Ángulo mejor proyección de trabajo: Oblicua anterior derecha 12°, caudal 14° Aorta abdominal Presenta un diámetro máximo de 15 mm, y un diámetro mínimo de 10 mm calcificacion: Severa Estenosis crítica del origen del tronco celíaco. Arteria mesentérica superior permeable. Oclusión de arteria renal izquierda y estenosis severa de arteria renal derecha. Estenosis severa del origen de la base del inferior. Arterias ilíacas diámetro mínimo (mm.) Derecha Iliaca común : 6, 7 Iliaca externa : 4,6 Femoral común : 7,8 Izquierda Iliaca común : 5,6 Iliaca externa : 6 Femoral común : 5 Arterias ilíacas diámetro calcificación: Derecha Iliaca común : moderada Iliaca externa : moderada Femoral común : leve Izquierda Iliaca común : moderada Iliaca externa : moderada Femoral común : leve Arterias ilíacas tortuosidad: Derecha Iliaca común : leve Iliaca externa : leve Femoral común : leve Izquierda Iliaca común : leve Iliaca externa : leve Femoral común : leve Otros hallazgos: Leve derrame pleural bilateral. Moderada calcificación del anillo valvular mitral en su aspecto lateral e inferior. Arterias coronarias con ateromatosis cálcica lesiones de aspecto significativa en CD proximal y DA media. Atrofia renal izquierda. Colelitiasis. Diverticulosis de colon. Hiperplasia de glándulas suprarrenales. Tráquea y bronquios principales permeables, engrosamiento difuso de las paredes bronquiales. Arterias subclavias, ateromatosis leve. Presentan diámetro aproximado de 6 mm a cada lado.
Impresión: Accesos vasculares iliofemorales de amplitud insuficiente. Estenosis crítica del tronco celíaco, oclusión de arteria renal izquierda y estenosis de arteria renal derecha. Estenosis significativa el origen de la mesentérica inferior. Enfermedad ateromatosa coronaria.